Informe de TC de tórax

Hallazgos:
Vía aérea principal permeable. No se observa imágenes de condensación. Nódulos pulmonares bilaterales sólidos de distribución aleatoria, el mayor en el segmento basal lateral del lóbulo inferior derecho, de 6 mm, estables en número y tamaño. Superficies pleurales y pericardio sin alteraciones. Corazón de tamaño normal. Disminución de calibre de la vena subclavia izquierda. Resto de vasos mediastínicos de calibre y trayecto conservado. Disminución de tamaño de las adenopatías descritas en exámenes previos, por ejemplo, la adenopatía supraclavicular izquierda mide 18 mm (antes 23 mm), la adenopatía paraaórtica mide 15 mm (previamente 21 mm), subcarinal mide 10 mm (previamente 21 mm), retrocrurales 9 mm (previamente 12 mm). Adenopatía de cadena mamaria interna izquierda no presenta cambios significativos (mide 13 mm) Reservorio de quimioterapia en región pectoral izquierda con extremo de su catéter en vena cava superior Esqueleto torácico sin lesiones infiltrativas evidentes. Secuelas de fracturas costales anteriores izquierdas. Atrofia de los músculos de la cintura escapular izquierda.

Impresión:
Disminución de tamaño de las adenopatías cervicales inferiores izquierdas y mediastínicas. Nódulos pulmonares bilaterales, estables. Signos de trombosis venosa crónica subclavia izquierda.